Informe de TC de tórax
Descripción de hallazgos: Árbol tráqueo-bronquial principal permeable. Densidades reticulares y en vidrio esmerilado parcheadas bilaterales, con pequeños focos de condensación peribroncovasculares con patrón perilobulillar. No se observa nódulos sospechosos mayores de 4 mm. No se observa derrame pleural. No se observa linfonodos mediastínicos aumentados de tamaño. Corazón de tamaño normal. Grandes vasos mediastínicos de trayecto y calibre normal. Algunas calcificaciones de la pared aórtica.
Impresión: Las alteraciones descritas, si bien pueden corresponder a un cuadro infeccioso pulmonar, con la distribución de los focos de condensación y patrón perilobulillar hacen pensar el diagnóstico de COP.